Tomografía computada de tórax

Descripción de hallazgos:
Vía aérea principal permeable. Leve engrosamiento de las paredes bronquiales e impactaciones mucosas bilaterales. Han aparecido opacidades nodulares centrolobulillares en vidrio esmerilado de predominio en lóbulos superiores. No se observa focos de condensación. Disminución de tamaño nódulo del segmento anterior del lóbulo superior derecho sólido que contacta la pleura mediastínica mide 6 mm (imagen 134). Nódulo sólido basal anteromedial del lóbulo inferior izquierdo 4 mm sin cambios (imagen 174). Leve enfisema pulmonar paraseptal y centrolobulillar estable. No se ha agregado derrame pleural. Grandes vasos mediastínicos de calibre normal, con calcificaciones parietales en la aorta. Origen de arteria vertebral izquierda en arco aórtico como variante. Catéter venoso epicutáneo derecho con extremo distal en vena cava superior. Corazón de tamaño normal. Leve derrame pericárdico. No han aparecido adenopatías mediastínicas. Esclerosis en el aspecto posteroinferior del cuerpo vertebral D3, sin cambios.

Impresión:
Aparición de opacidades nodulares en vidrio esmerilado centrolobulillares en lóbulos superiores, de aspecto inflamatorio-infeccioso. Disminución de tamaño la condensación nodular adyacente a la pleura mediastínica del LSD. Leve derrame pericárdico, de similar cuantía. Resto sin cambios significativos.